Antecedentes: Melanoma operado.
Descripción de hallazgos: Tráquea y bronquios permeables, de calibre conservado. Parénquima pulmonar sin focos de condensación ni nódulos sospechosos. No se observa derrame pleural. Grandes vasos del mediastino de trayecto y calibre conservado. Corazón de tamaño normal. No se observan linfonodos hiliares o mediastínicos aumentados de tamaño. No se identifican lesiones óseas. Cambios quirúrgicos en la región axilar izquierda.
Impresión diagnóstica: Examen sin hallazgos sugerentes diseminación de su enfermedad en el tórax.